Informe de TC de tórax

Hallazgos:
Aumento de tamaño de la masa hiliar derecha, con extensión endoluminal hacia el bronquio lobar superior derecho y amputación completa de éste. Invade la arteria interlobar la que presenta un defecto de llene redondeado de aproximadamente 11 mm de diámetro. Imagen similar se observa en la vena pulmonar superior derecha, completamente obliterada por invasión tumoral, con prolongación polipoidea hacia el lumen de la auricula de aproximadamente 2 cm de diámetro. Compromiso intersticial difuso con elementos de fibrosis sin cambios. No se observa derrame pleural. Adenopatías mediastínicas paratraqueales y masa mediastínica anterior sin cambios.